INFORME DE TC DE TÓRAX

HALLAZGOS:
Examen técnicamente adecuado, con buena opacificación de la arteria pulmonar y sus ramas. No se observan defectos de llene en el árbol arterial pulmonar compatibles con trombos. Tronco de la arteria pulmonar de 22 mm de diámetro. Cámaras cardíacas de tamaño conservado, con relación VD/VI < 1. No se identifica derrame pericárdico. Como variante anatómica se identifica un trayecto intrapulmonar del cayado de la ácigos, que determina la formación de cisura y “lóbulo” de la ácigos. El resto de grandes vasos mediastínicos mantiene calibre y trayecto conservados. Catéter venoso derecho con extremo distal en unión cavo atrial. No se observan linfonodos mediastínicos aumentado de tamaño. Moderado derrame pleural derecho. Árbol traqueo-bronquial principal permeable. Pequeño opacidad atelectásica basal izquierda y atelectasia parcial del lóbulo inferior derecho. Nódulo pulmonar de 4 mm en segmento anterior del lóbulo superior derecho (imagen 144) Esqueleto torácico sin lesiones traumáticas ni infiltrativas.

IMPRESIÓN:
Examen sin evidencia de tromboembolismo pulmonar. Derrame pleural derecho moderado. Atelectasia parcial del lóbulo inferior derecho y pequeño pase atelectásica basal izquierda. Nódulo pulmonar derecho, de naturaleza indeterminada.